Hallazgos:
Tubo traqueal bien posicionado a 37 mm de la carina. Tráquea bronquios principales permeables. Persiste el extenso compromiso parenquimatoso pulmonar bilateral, con condensación casi total de ambos lóbulos inferiores. Comparativamente con estudio previo han disminuido significativamente de densidad los focos de condensación de la língula, lóbulo medio y de ambos lóbulos superiores. Han progresado solamente unos pequeños focos de condensación en el segmento apicoposterior de lóbulo superior izquierdo. Las opacidades de morfología algo nodular y en vidrio esmerilado, más evidentes en lóbulos superiores, no muestran cambios significativos. Gruesas calcificaciones en el lóbulo superior derecho y medio, sin cambios Corazón de tamaño normal. Pericardio fino, sin derrame. No se observa derrame pleural significativo. Ateromatosis calcificada aórtica, supra aórtica y vasos coronarios. Tronco de la arteria pulmonar de calibre normal. Aumento de atenuación de las partes blandas de la región infraclavicular - axilar derecha, sin definir colecciones. Sonda enteral cursando por esófago torácico y avanzada al abdomen. Catéter venoso yugular derecho, con extremo distal en vena cava superior. Resto del estudio sin nuevos hallazgos.

Impresión:
Múltiples focos bilaterales de condensación y en vidrio esmerilado , algunos de los cuales han disminuido en densidad respecto a estudio previo. Se han agregado pequeños focos de condensación en el segmento apicoposterior de lóbulo superior izquierdo. Aumento de atenuación de las partes blandas de la región axilar e infraclavicular derecha inespecífica, hallazgo a correlacionar con antecedentes de procedimientos.